TC de tórax

Hallazgos:
Arbol traqueo bronquial principal permeable. Se observan extensos focos de condensación en ambos lóbulos inferiores y segmento lingular inferior del lóbulo superior izquierdo, los que presentan algunas áreas hipodensas en su interior, predominantemente a izquierda. Leve derrame pleural laminar bilateral. No se observa neumotórax. Grandes vasos mediastínicos de trayecto y calibre normales. Corazón de tamaño normal. No se observa derrame pericárdico. No se observa linfonodos aumentados de tamaño. Esqueleto torácico sin alteraciones.

Impresión:
Extensos focos de condensación en ambos lóbulos inferiores y segmento lingular inferior izquierdo. Considerar etiología aspirativa. Derrame pleural laminar bilateral.